Hallazgos:
Tráquea y bronquios principales permeables. Bronquiectasias cilíndricas y varicosas bilaterales, estas últimas asociadas a fenómenos de atelectasia cicatricial en lóbulo medio, língula y segmento posterior de ambos lóbulos superiores. Engrosamiento parietal bronquial difuso. Densidades centrolobulillares difusas, muchas de ellas con morfología en "árbol en brote". Tenue patrón de atenuación en mosaico en ambos pulmones. Tronco de la arteria pulmonar de calibre normal. Aorta de trayecto y calibre normales, con numerosas placas calcificadas. Linfonodos mediastínicos discretamente aumentados de tamaño. Corazón de tamaño normal. Pericardio fino. Calcificaciones en territorio de arterias coronarias. Numerosos nódulos pulmonares de distribución aleatoria, bilaterales, predominio periférico de hasta 9 mm, la mayoría con características morfológicas de sugerentes de linfonodos pulmonares Diminución de la densidad ósea. Acuñamiento del cuerpo vertebral de L2 Espondilosis dorsal leve. Quiste renal izquierdo de 15 mm, que impresiona de aspecto simple. Granulomas hepáticos.

Impresión:
Enfermedad de la vía aérea caracterizada por bronquiectasias y fenómenos de bronquiolitis constrictiva asociada. Hallazgos compatibles con compromiso infeccioso - inflamatorio de vía aérea pequeña . Dentro de los diferenciales considerar Mycobacteria no-TBC. Nódulos pulmonares bilaterales, la mayoría de ellas con características sugerentes de linfonodos intrapulmonares. Ateromatosis cálcica aortica y coronaria.